Tomografía computada de tórax
Descripción de hallazgos: Examen adquirido en prono, con artefacto de movimiento que limita parcialmente el estudio. Adecuada opacificación de la arteria pulmonar y sus ramas. No se observan defectos de llene en el árbol arterial pulmonar sugerentes de trombos. Tronco de la arteria pulmonar mide 23 mm. Grandes vasos mediastínicos sin alteraciones. Cámaras cardiacas de tamaño conservado, con relación VD/VI < 1. No se ha agregado derrame pericárdico. Ha aparecido extenso neumomediastino que compromete los compartimentos anterior, medio y posterior, disecando hacia cefálico los espacios carotídeos, mayor a derecha, hasta alcanzar el retrofaríngeo. Hacia caudal diseca hilios pulmonares, epipericardio y se extiende hasta el hiato diafragmático esofágico. Catéter de inserción periférica derecho con extremo distal en vena cava superior. Disminución de tamaño de adenopatías sobaórticas, actualmente de tamaño normal. No se ha agregado neumotórax ni derrame pleural. Árbol traqueo-bronquial principal permeable. Menor extensión y densidad de los focos neumónicos bilaterales, con regresión parcial del componente de vidrio esmerilado y menor densidad de las grandes condensaciones en lóbulos inferiores, siendo reemplazadas actualmente por vidrio esmerilado y focos condensantes más pequeños y parcheados con distribución periférica en banda con respeto subpleural y otras peribroncovasculares. Han aparecido algunas dilataciones bronquiolares en LM y lóbulos inferiores. Discreta sobredistensión de la vesícula biliar respecto al previo, mide 43 mm en eje transverso, sin cambios inflamatorios adyacentes. Esqueleto torácico sin lesiones de aspecto agresivo.
Impresión: Examen sin evidencias de tromboembolismo pulmonar. Ha aparecido extenso neumomediastino, con las características descritas. Menor extensión y densidad del compromiso parenquimatoso pulmonar global, con predominio actual de condensaciones parcheadas periféricas en banda y otras peribroncovasculares, con algunas características imagenológicas descritas en neumonía en organización. Disminución de tamaño de adenopatías subaórticas. Resto sin variaciones.